Informe de TC de tórax
Descripción de hallazgos: Tubo traqueal con extremo distal insinuado en bronquio derecho. Tráquea y bronquios principales permeables. Valoración del parénquima pulmonar limitada por artefacto de movimiento respiratorio, en esta condiciones se reconoce alteración de la arquitectura pulmonar con elementos de fibrosis, atelectasia pasiva con bronquios y vasos permeables de ambos lóbulos inferiores. Derrame pleural bilateral de escasa cuantía. Corazón y vasos mediastino de calibre y trayecto normal, ateroma parcialmente calcificado de la aorta torácica. Vía venosa yugular derecha con extremo distal en vena cava superior. Sonda enteral por esófago torácico con extremo distal dirigido al abdomen.
Impresión: Atelectasia pasiva parcial de lóbulos inferiores, leve derrame pleural bilateral. Enfermedad pulmonar intersticial con elementos de fibrosis. Tubo traqueal avanzado hasta insinuarse en bronquio frontal derecho.